Informe de TC de tórax

Hallazgos:
El árbol traqueobronquial principal se observa permeable. No se observa focos de condensación. En los segmentos basales del lobulo inferior izquierdo se identifica al menos 6 nódulos pulmonares, de aproximadamente 4 mm de diámetro. Nódulo periférico de 4 mm de diámetro en el segmento basal posterior del lobulo inferior. Las estructuras vasculares mediastínicas no presentan alteraciones, salvo algunas placas calcificadas en las paredes aórticas. No se observan linfonodos mediastínicos aumentados de tamaño. Cámaras cardiacas de tamaño normal.